Tomografía computada de tórax

Hallazgos:
Árbol traqueobronquial permeable. Secreciones ocupando parcialmente lumen de bronquio izquierdo. Patrón de atenuación en mosaico en forma difusa, de valoración limitada por artefacto de movimiento respiratorio. Condensación en los segmentos basales posterior y lateral del lobulo inferior derecho, bandas parenquimatosa a nivel del lóbulo medio de aspecto probablemente atelectasicas. Atelectasia en segmento posterior del lóbulo inferior izquierdo. Derrame pleural leve bilateral. Adenopatías paratraqueales (la mayor de 11.6 mm en su eje menor) , en ventana aorto pulmonar que mide 12 mm en su eje menor. Y subcarinal. Corazón de tamaño aumentado, tronco de la arteria pulmonar levemente dilatado (mide 31.8 mm), calcificaciones en coronarias, cayado de la aorta, tronco braquiocefálico y subclavia izquierda. Engrosamiento de hasta 4,5 mm. del pericardio, no calcificado. Colelitiasis multiple.

Impresión:
Signos de Hipertensión pulmonar. Patrón de atenuación pulmonar en mosaico, cuya etiología no se logra aclarar en este estudio, considerar complemento con angioTC. Engrosamiento no calcificado del pericardio. Condensaciones basales derechas. Atelectasia basal izquierda. Ateromatosis calcica aortica, tronco arteriales supraaorticos y coronarias. Adenopatias mediastinicas. Colelitiasis multiple.